Tomografía computada de tórax

Descripción de hallazgos:
Artefacto de movimiento respiratorio. Vía aérea principal permeable. No se observan imágenes de condensación. Atelectasia subsegmentaria del lóbulo inferior izquierdo. Tenues opacidades en vidrio esmerilado peribroncovasculares en el lóbulo medio, que pudieran ser de origen inflamatorio. Nódulo calcificado pulmonar izquierdo, benigno. No se observa derrame pleural ni neumotórax. Aorta permeable y de calibre normal, con placa de ateroma parcialmente calcificadas. Elongación de troncos supraaórticos. No se observa representación tras la inyección del medio de contraste de la vena yugular y subclavia proximal izquierda. Existe desarrollo de circulación colateral ipsilateral. Arteria pulmonar de calibre normal. Corazón de tamaño normal. No se observa linfonodos mediastínicos mayores de 10 mm. Pequeña hernia hiatal por deslizamiento. Aplastamientos vertebrales de T6 y L1.

Impresión:
Tenues opacidades en vidrio esmerilado pulmonares derechas, que pudieran ser de origen inflamatorio. Signos de trombosis crónica de vena yugular interna y subclavia izquierda. Fractura por aplastamiento de T6 y L1. Pequeña hernia hiatal por deslizamiento.